TC DE TÓRAX

HALLAZGOS:
Árbol traqueo-bronquial principal permeable. No se observa imágenes de condensación ni nódulos sospechosos. Engrosamiento septal periferico, asociado a áreas de atenuación en vidrio esmerilado y bronquiectasias y bronquiolectasias por tracción. Este compromiso es tanto periférico como peribroncovascular y con gradiente apicobasal. No se observa panalización. Quistes aéreos de 20 mm y 7 mm de diámetro en el lóbulo superior derecho. Superficies pleurales y pericardio sin alteraciones. Corazón de tamaño normal. Grandes vasos mediastínicos de trayecto. Tronco de la arteria pulmonar de 30 mm. Ateromatosis cálcica aortica. Linfonodo paratraqueal inferior derecho de 12 mm. Esqueleto torácico sin lesiones traumáticas ni destructivas. Pequeña hernia hiatal por deslizamiento. Pequeños nódulos tiroideos hipodensos, el mayor de 8 mm en el lóbulo derecho.

IMPRESIÓN DIAGNÓSTICA:
Enfermedad pulmonar difusa fibrosante inconsistente con UIP. Leve dilatación del tronco de la arteria pulmonar. Adenopatía mediastínica derecha, inespecífica. Ateromatosis cálcica aortica. Pequeña hernia hiatal. Nódulos tiroideos.